TC de tórax
Descripción de hallazgos: Examen limitado por limitada inspiración pulmonar y artefactos de movimiento. Tráquea y bronquios principales permeables. Acumulo de secreciones en la pared posterior de la tráquea e impactación mucosa en bronquios segmentarios y subsegmentarios de ambos lóbulos inferiores. Bronquiectasias cilíndricas aisladas en el segmento basal medial del lóbulo inferior derecho. Finas bandas atelectásicas en el lóbulo inferior izquierdo. Derrame pleural bilateral de leve a moderada cuantía. Estructuras vasculares mediastínicas de trayecto y calibre normales. Placas ateromatosas parcialmente calcificadas en el arco aórtico y vasos supraaórticos. Linfonodo paratraqueal inferior derecho y precarinal de 13 mm diámetro en el eje menor. Corazón de tamaño normal. Pericardio fino. Calcificaciones en arterias coronarias. Sonda transesofágica avanzada hasta duodeno.
Impresión diagnóstica: Derrame pleural bilateral de leve a moderada cuantía. Escasas bronquiectasias cilíndricas en lóbulo inferior derecho e imágenes de impactación mucosa bronquial. Adenopatía aislada paratraqueal inferior derecha y precarinal Ateromatosis aórtica y coronaria.